Antecedentes clínicos:
TVP. Obs tromboembolismo pulmonar.

Descripción de hallazgos:
En el territorio vascular pulmonar no se observan defectos de llene que sugieran trombos. El tronco de la arteria pulmonar de calibre conservado, mide 23 mm. Corazón normal sin signos sobrecarga derecha. Aorta de trayecto y calibre conservado. Placas de ateroma la pared aórtica y arteria coronaria. Linfonodos hiliares y mediastínicos de tamaño normal. Tráquea y bronquios permeables. Parénquima sin focos de condensación o nódulos mayores de 5 mm. No se observa derrame pleural. Estructura ósea sin lesiones.

Impresión:
Examen sin evidencia de tromboembolismo pulmonar.